TC de tórax

Descripción de hallazgos:
Tráquea y bronquios principales permeables. No se observan focos de condensación. No han aparecido nódulos sólidos Estabilidad en número, tamaño y densidad de los nódulos pulmonares en vidrio esmerilado de lóbulos superiores. Los de mayor tamaño se ubican en lóbulo superior izquierdo (p.ej. por mencionar algunos en imágenes 73, 90 y 156). Superficies pleurales sin alteraciones. Se ha agregado leve derrame pericárdico. Corazón de tamaño normal. Grandes vasos mediastínicos permeables y de calibre conservado. No se observan linfonodos mediastínicos, hiliares ni axilares aumentados de tamaño. Nódulos tiroideos izquierdos de hasta 7 mm. Persisten sin cambios las lesiones en vértebras dorsales, especialmente en T5. No se observa fracturas. Leve mayor tamaño de la lesión de partes blandas exofítica de la pared torácica anterior paraesternal izquierdo, mide 17 mm y medía 15 mm. Lesión exofítica dermo-epidérmica torácica anterior izquierda, de similares características, mide 16 mm

Impresión diagnóstica:
Nódulos pulmonares subsólidos bilaterales estables. Derrame pericárdico leve. Lesión cutánea exofítica torácica anterior, sin cambios. Lesiones en esqueleto torácico, en particular la de T5, estables. Nódulos tiroideos.